TC DE TÓRAX

HALLAZGOS:
Vía aérea principal permeable. Leve engrosamiento y dilatación bronquial en lóbulos inferiores. Opacidades en vidrio esmerilado subpleurales y en banda en lóbulos inferiores, que podrían estar dados por hipoinsuflación. Banda atelectásica lingular. No identifico focos de condensación. Enfisema paraseptal leve y trazas de enfisema centroacinar. Pequeños nódulos sólidos con patrón de calcificación benigno menores a 3 mm en lóbulos superiores. No se observa otros nódulos. No se identifica derrame pleural ni neumotórax. Corazón de tamaño normal, con adelgazamiento e hipodensidad subendocárdica en región apical del VI. Sin derrame pericárdico. Grandes vasos mediastínicos de trayecto y calibre normales. Linfonodo de 10 mm paratraqueal inferior derecho, inespecífico. Hernia hiatal, con fondo gástrico ascendido al tórax y dilatación del esófago torácico con contenido líquido. Nódulos tiroideos bilaterales, el mayor de 6 mm a derecha. Sin lesiones óseas de carácter agresivo. Cuerpo óseo corticado adyacente a la apófisis espinosa de T3.

IMPRESIÓN DIAGNÓSTICA:
Leve enfisema pulmonar. Secuela de infarto apical en VI. Pequeños nódulos tiroideos bilaterales. Hernia hiatal.